TOMOGRAFÍA COMPUTADA DE TÓRAX
HALLAZGOS: Árbol tráqueo bronquial principal permeable. En particular no se observan bronquiectasias. Pulmones sin imágenes de condensación ni nódulos mayores de 4 mm. Discreto engrosamiento del intersticio axial y periférico, asociado a vidrio esmerilado basal. Superficies pleurales y pericárdicas sin alteraciones. Corazón de tamaño normal. Placas calcificadas ateromatosas aórticas. Grandes vasos mediastínicos de calibre y trayecto conservado. Leve ateromatosis aórtica calcificada. No se observan linfonodos mediastínicos mayores de 10 mm. No se observa lesiones óseas traumáticas ni destructivas evidentes.
IMPRESIÓN: Discreto edema intersticial. Leve ateromatosis aórtica y coronaria.